Informe de TC de tórax
Descripción de hallazgos: Árbol traqueobronquial principal permeable. Disminución del volumen de lóbulos superior derecho y medio, asociado a bronquiectasias, contenido endobronquial y nódulos calcificados y bandas pleuroparenquimatosas, de aspecto cicatricial. No se observan focos de condensación ni derrame pleural. No identifico nódulos sospechosos. Patrón de atenuación en mosaico pulmonar bilateral, con atrapamiento aéreo en adquisición en espiración. Corazón de tamaño normal. Pericardio sin alteraciones. Tenues calcificaciones coronarias. Grandes vasos mediastínicos de trayecto y calibre normales. Algunas placas ateromatosas calcificadas en aorta. Linfonodos calcificados en el mediastino. No se observan adenopatías. Cambios postquirúrgicos de la pared torácica a derecha, con suturas en relación a algunos de los arcos costales posteriores. No se observan fracturas recientes ni lesiones agresivas. Calcificación puntiforme mamaria derecha.
Impresión: Atelectasia cicatricial de lóbulo superior derecho y lóbulo medio. Signos de bronquiolitis constrictiva bilateral. Cambios post quirúrgicos de la pared costal a derecha. Leve ateromatosis aortocoronaria.